INFORME DE TC DE TÓRAX

DESCRIPCIÓN DE HALLAZGOS:
Examen limitado por adquisición en espiración y artefacto de movimiento respiratorio. Vía aérea principal permeable. No se observa focos de condensación. Opacidad en banda en el segmento apicoposterior de lóbulo superior izquierdo. No se identifica nódulos pulmonares de carácter sospechoso. No se observa derrame pleural. Grandes vasos mediastínicos de calibre conservado. Extensas calcificaciones parietales aórticas y en troncos supraaórticos. Corazón con leve aumento de tamaño la aurícula izquierda. Calcificaciones en arterias coronarias y los velos de la válvula aórtica. No se observa derrame pericárdico. No se observaron adenopatías. Acuñamiento del cuerpo vertebral T10.

IMPRESIÓN DIAGNÓSTICA:
Extensa ateromatosis aortocoronaria. Leve cardiomegalia. Acuñamiento vertebral dorsal bajo.